TOMOGRAFÍA COMPUTADA DE TÓRAX

HALLAZGOS:
Vía aérea principal permeable. No se observa focos de condensación. Patrón de atenuación en mosaico pulmonar bilateral, con atrapamiento aéreo en adquisiciones en espiración. Algunas opacidades reticulares pulmonares bilaterales periféricas sin claro gradiente craneocaudal, asociadas a escasas bronquiolectasias por tracción. Nódulo de 5 mm en el segmento apical del lóbulo superior derecho. Nódulo de 8 mm en segmento anterior de lóbulo superior izquierdo. Otros pequeños nódulos pulmonares derechos menores de 3 mm. No se observa derrame pleural. Grandes vasos mediastínicos permeables y de calibre normal. Corazón de tamaño normal. Linfonodos mediastínicos menores de 10 mm. Linfonodos hiliares derechos calcificados. Esqueleto torácico sin lesiones destructivas.

IMPRESIÓN:
Signos de bronquiolitis constrictiva. Escasos cambios fibróticos pulmonares bilaterales. Nódulos pulmonares bilaterales de naturaleza indeterminada.